Hallazgos:
Nódulos calcificados de aspecto residual en el segmento ápico posterior del lóbulo superior izquierdo. Otro pequeño nódulo calcificado de aspecto residual en el segmento lingular superior. No se observa nódulos pulmonares sólidos no calcificados. Las estructuras vasculares mediastínicas no presentan alteraciones salvo una placa ateromatosa calcificada no oclusiva en el tronco arterial braquio cefálico derecho. No se observa linfonodos mediastínicos aumentados de tamaño. Cámaras cardíacas de tamaño normal. No se observa derrame pericárdico. No se observa derrame pleural.